Tomografía computada de tórax

Descripción de hallazgos:
Árbol traqueo-bronquial principal permeable. No se observa sin imágenes de condensación ni nódulos mayores de 6 mm. atelectasias subsegmentarias bibasales. Superficies pleurales y pericardio sin alteraciones. Corazón de tamaño normal. Grandes vasos mediastínicos de trayecto y calibre normales. No se observan linfonodos mediastínicos aumentados de tamaño. Pequeño resalte cortical en el aspecto lateral izquierdo del manubrio esternal, con una distracción máxima de 2 mm.

Impresión:
Pequeño resalte cortical en el aspecto lateral izquierdo del manubrio esternal, inespecifico. Correlacionar clinicamente. Resto del estudio sin hallazgos significativos.